Tomografía computada de tórax
Hallazgos: Árbol traqueo bronquial principal permeable. Pulmones insuflados, sin áreas de consolidación ni signos de linfangitis. Pequeñas imágenes de impactación mucosa bronquial. Nódulo cisural de 2 mm en lóbulo superior derecho (imagen 71). Nódulo cisural de 2 mm del lóbulo inferior izquierdo (imagen 63). En este estudio no contrastado no se demostró adenopatías en mediastino. Corazón y vasos de aspecto normal. Estructura ósea sin evidencias de una lesión.
Impresión diagnóstica: Diminutos nódulos pulmonares, de naturaleza indeterminada.